Tomografía computada de tórax

Hallazgos:
Vía aérea central principal permeable. Algunas secreciones traqueales. Engrosamiento bronquial difuso. Opacidades de relleno y densidades en vidrio esmerilado bilaterales de distribución preferente peribroncovascular, localizadas en la bifurcación de los segmentos basales de ambos lóbulos inferiores y escasas pericisurales en segmento lateral del lóbulo medio. Bandas parenquimatosas de aspecto atelectásico, las más significativas en segmentos anterior del lóbulo superior izquierdo, posterior del lóbulo superior derecho, língula y en lóbulo inferior derecho. En el lóbulo superior izquierdo y língula se asocian a leves bronquiectasias. Patrón de atenuación en mosaico que se acentúa en espiración y signos sugerentes de atrapamiento aéreo. No se observan nódulos pulmonares de aspecto sospechoso. No se observa derrame pleural ni pericárdico. Engrosamiento septal liso hacia las bases pulmonares, de aspecto congestivo. Corazón marcadamente aumentado de tamaño, con dilatación de cavidades derechas. Calcificaciones en vasos coronarios. Tronco de la arteria pulmonar dilatado, mide 38 mm. Aorta torácica de calibre normal, con moderada calcificación parietal en el arco y segmento descendente. Troncos vasculares supraaórticos de configuración habitual, con calcificaciones en sus orígenes. No se observan linfonodos mediastínicos mayores de 10 mm. Esqueleto torácico sin lesiones destructivas evidentes. Pequeña hernia hiatal por deslizamiento.

Impresión diagnóstica:
Opacidades de relleno alveolar y densidades en vidrio esmerilado bilaterales peribroncovasculares que impresionan de aspecto congestivo. Un origen inflamatorio infeccioso no es posible descartar. Patrón de atenuación con atrapamiento aéreo, hallazgos sugerentes de enfermedad de la vía aérea. Cardiomegalia con dilatación de cavidades derechas. Signos de hipertensión pulmonar. Ateromatosis aortocoronaria y de vasos supraaórticos.